TOMOGRAFÍA COMPUTADA DE TÓRAX
HALLAZGOS: Árbol traqueo bronquial principal permeable. Bronquio traqueal inferior derecho de eje del segmento apical de LSD, como variante anatómica. No se observan focos de condensación ni nódulos pulmonares mayores de 4 mm. Superficies pleurales y pericardio sin alteraciones. Corazón de tamaño normal. Grandes vasos mediastínicos de calibre y trayecto conservados. Placas ateromatosas calcificadas de pared aórtica y arterias coronarias. No se observan linfonodos mayores a 10 mm en el mediastino. Numerosas várices periesofágicas en tercio medio y distal. Sonda enteral avanzada hacia intestino delgado. Esqueleto torácico sin lesiones infiltrativas evidentes.
IMPRESIÓN: Sin evidencias de diseminación del primario conocido a nivel torácico. Várices periesofágicas. Ateromatosis aórtica y de arterias coronarias.